TC de tórax
Descripción de hallazgos: Artefacto de movimiento respiratorio que limita parcialmente la calidad de imagen. Vía aérea principal permeable. Engrosamiento bronquial, mayor en lóbulos inferiores. Han aparecido opacidades focales en vidrio esmerilado bilaterales, algunos periféricos y otros peribronquiales, más evidentes en lóbulos superiores. Resolución del derrame pleural bilateral, con reexpansión de lóbulos inferiores, donde actualmente se aprecian opacidades en vidrio esmerilado con tendencia a condensar hacia la periferia y aspecto posterior de ambos lóbulos inferiores. Persiste de menor cuantía el engrosamiento septal, más evidente hacia las regiones declives.. Grandes vasos mediastínicos sin cambios. Ateromatosis aortocoronaria y de troncos supraórticos. Cámaras cardíacas izquierdas de tamaño límite normal. Calcificaciones en planos aórtico y mitral. Pericardio sin derrame significativo. Linfonodos mediastínicos menores de 10 mm, algunos con calcificaciones. Esqueleto torácico sin lesiones agresivas.
Impresión: Si bien persisten algunos signos de congestión pulmonar, la aparición en este control de opacidades focales en vidrio esmerilado en lóbulos superiores e imágenes de condensación periféricos en lóbulos inferiores, son sospechosos de neumonía COVID-19. Resolución del derrame pleural bilateral. Resto sin cambios.